Informe de TC de tórax
Hallazgos: Árbol tráqueo-bronquial principal permeable. Grandes vasos mediastínicos de trayecto y calibre normal. Pulmones bien insuflados, sin sombras de condensación Nódulos de 4 mm en segmentos posterior y medial del LID. Mínimo derrame pleural izquierdo. No se observa linfonodos mediastínicos mayores a 10 mm. Corazón de tamaño normal. Calcificaciones parietales aorticas y en arteria descendente anterior.
Impresión: Nódulos en lóbulo inferior derecho, de aspecto inespecífico. Ateromatosis calcica aortica y coronaria.